Tomografía computada de tórax
Hallazgos: Árbol tráqueo-bronquial principal permeable. Grandes vasos mediastínicos de trayecto y calibre normal. Aumento de calibre de la arteria bronquial derecha, que nace del arco aórtico, presente en examen previo. Nódulo de 21 mm en la língula (previamente media 21 mm). Nódulo en el segmento basal posterior del LII de 6mm (previamente medía 8 mm). Nódulo basal posterior del LII de 12 mm (previamente de 19 mm). Nódulo de 10mm (previamente media 13mm) en el segmento anteromedial del LII. Masa en el segmento apical del LSD mide aproximadamente 30mm, sin cambios significativos. Masa de 37 x 23 mm (previamente de 42 x 31mm) en el segmento anterior del LSD. Enfisema paraseptal y centrolobullillar, asociado a bulas apicales, sin cambios significativos. No se observa derrame pleural. No se observa linfonodos mediastínicos aumentados de tamaño. Corazón de tamaño normal.
Impresión diagnóstica: Control neoplasia pulmonar, con disminución de tamaño de nódulos y masas respecto a examen previo. Enfisema pulmonar.